Antecedentes: Crisis de angustia.
Hallazgos: Arbol tráqueo bronquial principal permeable. Pulmones adecuadamente insuflados. Nódulo sólido de 5 mm en el segmento basal anterior del lóbulo inferior derecho, yuxtadiafragmático (imagen 112). Banda atelectásica subsegmentaria en el segmento anterior del lóbulo superior derecho. Superficies pleurales sin alteraciones. Corazón de tamaño normal. Pericardio sin alteraciones. Grandes vasos mediastínicos de trayecto y calibre conservados. Placa de ateromas calcificadas aórticas, tronco supraaórticos y coronarias. No se identifica linfonodos mediastínicos aumentados de tamaño. Cambios degenerativos en la columna dorsal y articulación esterno clavicular izquierda.
Impresión diagnóstica: Banda atelectásica pulmonar derecha. Pequeño nodulo pulmonar del LID de naturaleza indeterminada. Ateromatosis cálcica aórtica, tronco supraaórticos y coronarias.